TC de tórax
Descripción de hallazgos: Examen técnicamente adecuado, con buena opacificación de la arteria pulmonar y sus ramas. No se observan defectos de llene en el árbol arterial pulmonar compatibles con trombos. Tronco de la arteria pulmonar de 30 mm de diámetro. Cámaras cardiacas de tamaño conservado, con relación VD/VI < 1. No se observa derrame pericárdico. Grandes vasos mediastínicos sin alteraciones. Ateromatosis mixta aortocoronaria y de vasos supraaórticos. No se observan linfonodos mediastínicos aumentados de tamaño. Adenopatía en ligamento pulmonar izquierdo, de 11 mm. Superficies pleurales y pericardio sin alteraciones. Tráquea y bronquios fuentes permeables. Resección del lóbulo inferior izquierdo, con ausencia visualización del bronquio para este lóbulo, clips quirúrgicos. Trazas de enfisema centrolobulillar de predominio en lóbulos superiores a derecha. Micronódulos de distribución perilinfática y subpleural presentan todos los lóbulos de predominio en el lóbulo superior derecho. Atelectasias subsegmentaria basal derecha. No se observa focos de condensación, derrame pleural ni neumotórax. Cambios degenerativos de columna dorsal. Sonda enteral con extremo distal con loop en U en esófago distal. Reservorio de quimioterapia con extremo distal del catéter en vena cava superior.
Impresión: Examen sin evidencias de tromboembolismo pulmonar. Micronódulos de distribución perilinfática subpleural que podría estar en contexto de neumoconiosis vs linfangitis carcinomatosa. Enfisema pulmonar. Adenopatía ligamento pulmonar izquierdo. Dilatación del tronco arteria pulmonar. Ateromatosis aortocoronaria y vasos supraaórticos. Sonda enteral con extremo distal con loop en U en esófago distal.